Informe de TC de tórax
Hallazgos: Tubo traqueal bien situado. Tráquea y bronquios permeables, de calibre normal. En hemitórax derecho se observa algunos focos en vidrio esmerilado y condensación periférica en el segmento posterior del lóbulo superior. Condensación en el segmento basal posterior y lateral del lóbulo inferior derecho, asociado a leve derrame pleural. Condensación lobar inferior izquierda, con zonas hipodensas e imágenes aéreas en su espesor, compatible con una neumonía necrotizante. Dos tubos de drenaje pleura izquierdol, uno de ellos en la región anterior y otro en la región apical, no relacionados con el leve derrame pleural de este lado. Grandes vasos de trayecto y calibre conservado. Corazón de tamaño normal. Leve cantidad de líquido pericárdico. Linfonodos mediastínicos de tamaño normal. Linfonodos hiliares izquierdos aumentados levemente de tamaño. Neumotórax marginal izquierdo. Leve enfisema de las partes blandas de la pared torácica izquierda.
Impresión: Condensación pulmonar bilateral, mayor a izquierda con focos de necrosis intraparenquimatosa en el lóbulo inferior izquierdo. Leve derrame pleural bilateral. Neumotórax marginal izquierdo.